TC de tórax
Antecedentes clínicos: Obs neumonía.
Descripción de hallazgos: Vía aérea permeable. No se observan focos de condensación. Atelectasias posteriores en los lóbulos inferiores bilaterales. No se observan nódulos mayores de 5 mm. No se observa derrame pleural. Aorta de trayecto y calibre conservado. Arteria pulmonar de calibre normal. Corazón de tamaño normal. Linfonodos mediastínicos e hiliares de tamaño normal. Esófago de grosor conservado. Hiperdensidad en la mama derecha hacia los cuadrantes internos. Extenso compromiso óseo lítico y cambios reparativos. Fracturas costales múltiples y fracturas de cuerpos vertebrales.
Impresión: Examen sin hallazgos sospechosos de neumonía. Atelectasias posteriores bilaterales. Densidad asimétrica en la mama derecha. Extenso compromiso óseo lítico de aspecto secundario.